Tomografía computada de tórax
Descripción de hallazgos: Arbol traqueo bronquial principal permeable. Leve engrosamiento de las paredes bronquiales bilateral. Pequeñas opacidades nodulares centrolobulillares hacia los lóbulos inferiores, mayor a derecha. No observo focos de condensación. No identifico nódulos pulmonares sospechosos. No observo derrame pleural. Corazón levemente aumentado de tamaño, no observo derrame pericardico. Ateromatosis cálcica de arterias coronarias. Grandes vasos mediastínicos de calibre y trayecto normales. Placas de ateroma parcialmente calcificadas en arco aórtico. No se observa linfonodos mediastínicos aumentados de tamaño. Esqueleto torácico sin lesiones óseas traumáticas ni infiltrativas evidentes.
Impresión: Signos inflamatorios de la vía aérea. Leve cardiomegalia. Ateromatosis aórtica y de arterias coronarias.